INFORME DE TC DE TÓRAX
HALLAZGOS: Árbol traqueo-bronquial principal permeable. Contenido hipodenso a nivel de la tráquea distal. Pulmones hipoinsuflados. Se observa condensación atelectásica a nivel de los segmentos basales del LID, asociado a moderado derrame pleural ipsilateral. Mínimo derrame pleural laminar izquierdo. Leve cantidad de neumotórax derecho. Grandes vasos mediastínicos de trayecto normal. Aorta elongada con múltiples placas de ateroma calcificado intraparietales. Ateromatosis cálcica de arterias coronarias y vasos supraaórticos. Cardiomegalia. No se observan linfonodos mediastínicos aumentados de tamaño. Se observa fractura de los arcos costales posteriores de la 8° a 12° costillas derechas, con desplazamiento significativo hacia el parénquima pulmonar de la 9° y 10° costillas y fracturas del arco posterior de la 9° a 11 ° costillas izquierdas, sin desplazamiento significativo. Enfisema subcutáneo a nivel de las partes blandas de la región pectoral y axilar derecha. Fractura por aplastamiento del cuerpo vertebral T7 Incidentalmente se observa vesícula con contenido denso.
IMPRESIÓN: Fracturas costales asociado a neumotórax derecho, derrame pleural ipsilateral y focos de condensación atelectásica a nivel basal del LID. Enfisema subcutáneo de las partes blandas de la región pectoral y axilar derecha. Fractura por aplastamiento del cuerpo vertebral T7 Ateromatosis cálcica aortica , de vasos supraaórticos y de arterias coronarias. Probable colelitiasis, que se sugiere estudiar con ultrasonido.